TC de tórax
Hallazgos: Tubo traqueal bien posicionado. Vía venosa central supraclavia derecha con extremo distal en vena cava superior. Tráquea y bronquios principales permeables. Condensación con disminución de volumen de la porción dependiente de ambos campos pulmonares. Derrame pleural bilateral de leve cuantía. Sonda enteral por esófago torácico con extremo distal dirigido al abdomen. No se observa neumotórax.